Tomografía computada de tórax
Descripción de hallazgos: Examen técnicamente adecuado, con buena opacificación de la arteria pulmonar y sus ramas. No se observan defectos de llene en el árbol arterial pulmonar compatibles con trombos. Tronco de la arteria pulmonar de 31 mm de diámetro. Corazón de tamaño aumentado en forma global. Cámaras cardiacas con una relación VD/VI < 1. Anillo metálico aórtico y malla protésica compatibles con prótesis valvular y vascular aórtica. No se observan linfonodos mediastínicos aumentados de tamaño. Derrame pleural moderado derecho a derecha. Superficie pleural izquierda y pericardio sin alteraciones. Árbol traqueo-bronquial principal permeable. Pulmones levemente hipoinsuflados. Opacidad focal en los segmentos basales medial y posterior derechos compatible con un foco de condensación - atelectasia. Esqueleto torácico sin lesiones de carácter destructivo. Marcados cambios degenerativos multisegmentarios. Marcapasos en la pared torácica izquierda, con electrodos en aurícula y ventrículo derechos. Suturas metálicas de esternotomía, continuas.
Impresión: Examen sin evidencias de tromboembolismo pulmonar. Cardiomegalia. Derrame pleural derecho moderado. Foco de condensación - atelectasia basal derecho.